Tomografía computada de tórax

Hallazgos:
Examen limitado por artefacto de movimiento del paciente. Árbol tráqueo-bronquial principal permeable. Aneurisma de aorta descendente con endoprótesis vascular desde la porción posterior del arco aórtico hasta nivel de T8. La dilatación alcanza hasta hiato diafragmático. La zona de mayor dilatación mide 54 mm. Pulmones hipoinsuflados, con múltiples focos de condensación con halo en vidrio esmerilado y bandas atelectásicas, uno de ellos cavitado en el lóbulo superior derecho y otro en lóbulo medio. Leve derrame pleural laminar bilateral. No se observa linfonodos mediastínicos aumentados de tamaño. Corazón de tamaño normal. Fracturas costales izquierdas consolidadas.

Impresión:
Condensaciones multifocales en ambos campos pulmonares, posiblemente de origen infeccioso. Aneurisma de aorta descendente tratada con endoprotesis. Derrame pleural leve bilateral.